TC de tórax

Hallazgos:
Arbol tráqueo bronquial principal permeable. Tubo traqueal con extremo distal a 52 mm de la carina. Condensación - atelectasia de ambos lóbulos inferiores, mayor a derecha, de menor cuantía que en examen previa. Se ha resuelto atelectasia parcial del lóbulo medio. Persiste el leve derrame pleural bilateral, de menor cuantía que en examen previo. Persiste el material lineal hiperdenso en el lóbulo inferior derecho. Leve cardiomegalia. No se observa derrame pericárdico. Vasos mediastínicos de trayecto conservado. Examen limitado por artefacto de movimiento cardíaco. Catéteres venosos centrales yugulares bilaterales, ambos con extremos distales a nivel de vena cava superior. Linfonodos mediastinicos de calibre conservado. Sondas enterales (2) transcurriendo por esófago, con extremos distales infradiafragmáticos.

Impresión:
Atelectasias parciales de ambos lóbulos inferiores, de menor cuantía que en estudio previo. Derrame pleural bilateral de menor cuantía que en examen previo. Cardiomegalia.